Tomografía computada de tórax
Descripción de hallazgos: Traquea y bronquios de calibre normal, con secreciones bronquiales derechas y traqueales. Derrame pleural bilateral. Atelectasia pasiva de ambos lóbulos inferiores, mayor a derecha. Grandes vasos de trayecto y calibre conservados. Corazón de tamaño normal. Pericardio sin alteraciones. Linfonodos hiliares y mediastínicos de tamaño normal. Tubo traqueal con extremo distal en la región subglótica. Vías venosas en tronco braquiocefálico. Sonda enteral con extremo infradiafragmático.
Impresión: Derrame pleural bilateral. Atelectasia en los lóbulos inferiores, asociadas al derrame. Secreciones broquiales y traqueales, con obstrucción parcial en el lóbulo inferior derecho.